Tomografía computada de tórax

Hallazgos:
Tráquea y bronquios principales permeables. Engrosamiento bronquial difuso y algunas imágenes de impactación mucosa de la vía aérea distal. No se identifican imágenes de condensación ni nódulos pulmonares mayores de 5 mm. Grandes vasos mediastínicos de calibre y trayecto conservados. Origen de la AC común izquierda del tronco braquiocefálico como variante anatómica. Placas ateromatosas hipodensas parcialmente calcificadas en aorta y en troncos supraaórticos. Destaca una placa hipodensa parcialmente calcificada en arteria subclavia izquierda, que determina una estenosis de al menos un 50% del lumen vascular. Pericardio y superficies pleurales sin alteraciones. Corazón de tamaño normal. No se identifican linfonodos mediastínicos mayores 10 mm. Esqueleto torácico sin lesiones de aspecto infiltrativo ni destructivo evidentes.

Impresión:
Signos inflamatorios de la pequeña vía aérea distal posiblemente en contexto de hábito tabáquico. Ateromatosis aórtica y de vasos supraaórticos.